INFORME DE TC DE TÓRAX

HALLAZGOS:
Vía aérea principal permeable. Algunas impactaciones mucosas de la vía aérea periférica. Nódulo sólido endobronquial de 7 mm en segmento lateral del lóbulo inferior izquierdo, sin cambios respecto a examen previo (imagen 210). Nódulos pulmonares bilaterales sólidos con calcificación central hasta 5 mm, estables en tamaño y número respecto a examen previo 11/10/2016. Enfisema pulmonar centrolobulillar bilateral. Superficies pleurales lisas. No se observa derrame pleural. Corazón de tamaño normal. Grandes vasos del mediastino de calibre normal y permeables. Linfonodo paratraqueal inferior izquierdo de 10 mm sin cambios. Esqueleto torácico sin lesiones traumáticas ni destructivas. Reservorio de quimioterapia en región pectoral izquierda con catéter con extremo distal en vena cava superior.

IMPRESIÓN:
Nódulos pulmonares bilaterales estables respecto a controles previos. Leve enfisema centrolobulillar.